Informe de TC de tórax

Hallazgos:
Vía aérea central permeable. Engrosamiento difuso de las paredes bronquiales de aspecto inflamatorio, no observo bronquiectasias. Parénquima pulmonar de volumen y arquitectura conservados, presentando múltiples focos de relleno alveolar peribronquiales en el campo pulmonar derecho, y escasas opacidades tenues en el lóbulo inferior izquierdo, de aspecto bronconeumónico, sin nódulos o masas pulmonares sospechosos. Existe un mínimo derrame pleural bilateral sin evidenciar encapsulamiento. El corazón y los vasos del mediastino son de calibre y trayecto normal, no se aprecian adenopatías mediastínicas. Calcificación mínima de la válvula aórtica y la pared de los troncos supraaórticos.

Impresión diagnóstica:
Hallazgos sugerentes de bronconeumonía de predominio en campo pulmonar derecho. Mínimo derrame pleural asociado, no complicado. Ateromatosis aórtica.